Informe de TC de tórax

Descripción de hallazgos:
Árbol tráqueo-bronquial principal permeable. Leve engrosamiento bronquial bilateral. Densidades parenquimatosas en banda bilaterales en ambos lóbulos inferiores, de aspecto a atelectásico. Nódulo pulmonar sólido de 5 mm con bordes irregulares en el segmento superior del lóbulo inferior derecho, con leve retracción de la cisura mayor (imagen 185). No se identifica focos de condensación ni otros nódulos pulmonares sospechosos. Superficies pleurales y pericardio sin alteraciones. Corazón de tamaño normal. Grandes vasos mediastínicos de trayecto y calibre normales. Placas de ateroma calcificadas en aorta descendente y origen de troncos supraaórticos. No se observa linfonodos mediastínicos aumentados de tamaño. Cambios degenerativos multisegmentarios de la columna dorsal. Esqueleto torácico sin lesiones infiltrativas.

Impresión:
Nódulo sólido del lóbulo inferior derecho de naturaleza indeterminada. Bandas atelectásicas basales. Ateromatosis aórtica calcificada. Se sugiere controlar.